TC de tórax
Descripción de hallazgos: Árbol traqueo bronquial principal permeable. Engrosamiento de paredes bronquiales. No se observan imágenes de condensación. Ya no es evidente el nódulo en el segmento superior del lóbulo inferior derecho visualizado en examen previo. Moderado enfisema de predominio paraseptal y apical, con bulas apicales de hasta 44 mm sin cambios. Escaso retículo intralobulillar en el aspecto posterior de ambas bases pulmonares, que puede estar en el contexto de hipoinsuflación. No se observa derrame pleural. Corazón de tamaño normal. Líquido pericárdico laminar. Aumento de calibre de la aorta ascendente de hasta 40 mm, sin cambios. Tronco de la arteria pulmonar de calibre normal. Leve ateromatosis cálcica aórtica y de vasos supra aórticos. Catéter de reservorio de quimioterapia en pared costal superior izquierda. Catéter con extremo distal en vena cava superior. No se observan linfonodos mediastínicos aumentados de tamaño. Lesiones escleróticas en columna dorsal, costillas bilaterales y cintura escapular izquierda sin cambios significativos respecto a examen previo. Aplastamiento del cuerpo vertebral T2 y T9. Fracturas costales bilaterales antiguas.
Impresión: Resolución de nódulo pulmonar en lóbulo inferior derecho, lo que sugiere origen inflamatorio. Moderado enfisema pulmonar. Lesiones escleróticas en columna dorsal, costales y cintura escapular sin cambios. Ateromatosis cálcica aórtica y de vasos supra aórticos.